TC de tórax

Descripción de hallazgos:
Árbol traqueobronquial principal permeable. No se observan imágenes de condensación ni nódulos sospechosos. Superficies pleurales y pericardio sin alteraciones. Corazón de tamaño normal. Grandes vasos mediastínicos de calibre y trayecto normales, permeables. Leve ateromatosis cálcica aórtica. Linfonodos mediastínicos de tamaño normal. Catéter reservorio de quimoiterapia en pared torácica superior izquierda, con caterer con extremo distal en vena cava superior. Linfonodos cervicales inferiores y retrocrurales sin cambios significativos en los controles. Esqueleto torácico sin lesiones traumáticas ni infiltrativas.

Impresión:
Examen sin evidencia de diseminación torácica de primario conocido. Leve ateromatosis cálcica aórtica.